Tomografía computada de tórax

Antecedentes clínicos:
Tabaquismo crónico activo. Obesidad.

Hallazgos:
Árbol Traqueo-bronquial principal permeable. Leve engrosamiento bronquial. No se observan imágenes de condensación ni nódulos pulmonares sospechosos. Escasos micronódulos periféricos, posiblemente por bronquiolitis respiratoria. Pericardio sin alteraciones. No se observa derrame pleural. Grandes vasos mediastínicos de calibre y trayecto normales. Corazón de tamaño normal. Extensas calcificaciones en vasos coronarios. No se observan linfonodos mediastínicos aumentados de tamaño. Esqueleto torácico sin lesiones infiltrativas ni destructivas evidentes. Cambios degenerativos en columna dorsal.

Impresión:
Extensa ateromatosis de vasos coronarios.